TC de tórax

Hallazgos:
Vía aérea principal permeable. Focos parcheados de vidrio esmerilado asociado a engrosamiento septal liso, con patrón “en empedrado”, de distribución periférica y peribroncovascular, con compromiso extenso de todos los lóbulos pulmonares. Se asocia a pequeños focos de condensación en el segmento posterior del lóbulo superior derecho, superior del lóbulo inferior izquierdo y basales posteriores de los lóbulos inferiores, con signo del atolón en la base izquierda. Discretas bronquiectasias cilíndricas en segmentos basales de ambos lóbulos inferiores. No se identifica derrame pleural. Grandes vasos mediastínicos de trayecto y calibre normal. Corazón de tamaño normal, no se observa derrame pericárdico. Adenopatías retrotraqueal y subcarinales de hasta 12 mm. No se observa lesiones óseas de aspecto agresivo.

Impresión diagnóstica:
Hallazgos altamente sugerentes de neumonía COVID 19, con algunos signos de organización. Adenopatías mediastínicas.